TC de tórax

Hallazgos:
Tráquea y bronquios permeables. Secreciones en la tráquea. Leve engrosamiento bronquial central. No se observan focos de condensación. Escasos quistes enfisematosos. Disminución de volumen del lóbulo inferior derecho y banda parenquimatosa basal posterior. Pequeños nódulos pleurales derechos pequeños, más evidentes en la cisura mayor y en la superficie diafragmática. No se observa derrame pleural. Grandes vasos del mediastino de trayecto y calibre conservado. Linfonodos periesofágico levemente aumentado de tamaño. Nódulo en relación a la pared del tercio medio del esófago de 13 mm No se observan adenopatias supraclaviculares o axilares. Corazón de tamaño normal. Pericardio sin alteraciones. Glándula tiroides aumentada de tamaño, con un nódulo en el lóbulo derecho de 15 mm, con algunas calcificaciones. Calcificaciones gruesas en el lóbulo izquierdo. No se observa lesiones óseas destructivas.

Impresión:
Pequeños nódulos pleurales basales derechos que no puedo definir si corresponden sólo a linfonodos, nódulos residuales o eventualmente una manifestación inicial de una enfermedad neoplásica pleural. Nódulo en relación a la pared del esófago que puede corresponder a un ganglio o un nódulo parietal. Linfonodos periesofágico levemente aumentado de tamaño. Bocio nodular.